Tomografía computada de tórax
Hallazgos: Árbol traqueo-bronquial principal permeable. Leve engrosamiento de la pared bronquial, sin cambios. Nódulo pulmonar sólido de 3 mm en el segmento anterior del lóbulo superior derecho visible en estudio previo, sin cambios de tamaño. No se identifica nódulos de aspecto sospechoso. Linfonodo adyacente a la cisura menor, sin cambios significativos de tamaño. Parénquima pulmonar con patrón reticular intralobulillar de predominio basal y periférico bilateral, con algunas osificaciones dendritoformes basales y bronquiolectasias por tracción, sin panalización, cambios que no han variado significativamente. Ha disminuido el vidrio esmerilado del examen previo, actualmente sólo corresponde a opacidades tenues basales y periféricas. No se identifica imágenes de condensación. No se identifica derrame pleural ni pericardico. Grandes vasos mediastínicos de trayecto y calibre normal. Tronco de la arteria pulmonar de 29 mm de diámetro, sin cambios. Placas de ateroma parcialmente calcificadas aórticas y en troncos supraaórticos. Persisten adenopatías paratraqueales inferiores e hiliares derechas de hasta 11 mm, sin cambios de tamaño. Corazón de tamaño normal. Algunas calcificaciones en arterias coronarias. No se identifica lesiones óseas traumáticas ni destructivas. Foco de enostosis en el arco posterior de la octava costilla derecha. Pequeño nódulo hipodenso tiroideo izquierdo. Lesiones de aspecto quístico renales derechas.
Impresión diagnóstica: Enfermedad pulmonar difusa, con patrón de probable UIP, estable. Adenopatías mediastínicas e hiliares derechas, sin cambios respecto a estudio previo. Ateromatosis aortocoronaria.